TC de tórax
Hallazgos: Árbol traqueo-bronquial principal permeable. No se identifica imágenes de condensación. Estabilidad en los nódulos en vidrio esmerilado en el segmento apicoposterior del lóbulo superior izquierdo de 4 y 6 mm (imagen 62 y 61) y del segmento superior del lóbulo inferior izquierdo de 4 mm (imagen 109). Pequeños nódulos sólidos pulmonares bilaterales de hasta 4 mm, sin cambios significativos. Bandas atelectásicas subsegmentarias en el segmento basal posterior del LII. Superficies pleurales y pericardio sin alteraciones. Corazón de tamaño normal. Placas ateromatosas calcificadas en la aorta torácica y en el origen de los vasos supraaórticos. No se observa linfonodos mediastínicos aumentados de tamaño. Esqueleto torácico sin lesiones traumáticas ni erosivas evidentes. Hernia hiatal por deslizamiento, sin cambios. Calcificación puntiforme en la región pectoral izquierda. Quistes parapiélicos renales izquierdos.
Impresión diagnóstica: Estabilidad de los pequeños nódulos pulmonares sólidos y en vidrio esmerilado que se controlan. Ateromatosis cálcica aortica y de los vasos supraaórticos. Hernia hiatal por deslizamiento.